TC DE TÓRAX
HALLAZGOS: Arbol traqueobronquial principal permeable, con bronquiectasias cilindricas en segmentos apical del lóbulo superior derecho, basal anterior del lóbulo inferior derecho, lingulares superiores y superior del lóbulo inferior izquierdo. Se evidencia múltiples opacidades en árbol en brote en ambos campos pulmonares, predominando en los segmentos con bronquiectasias. En relación a tomografía computada de enero del 2011 se evidencia aumento de estas imágenes. En el segmento lateral del lóbulo medio se observan pequeñas condensaciones, algunas de aspecto nodular, no evidentes en estudio previo. Bandas parenquimatosas compatibles con atelectasias en ambos lobulos inferiores. No se evidencia derrame pleural ni neumotórax. Grandes vasos mediastínicos de calibre y trayecto conservado. Cámaras cardiacas de adecuada amplitud.
IMPRESIÓN: Bronquiectasias múltiples asociadas a imágenes de árbol en brote, compatible con bronquiolitis, sugerentes de infección por micobacterias. Las alteraciones han progresado respecto a estudio previo.